Tomografía computada de tórax
Hallazgos: Tráquea y bronquios principales permeables. No se observan focos de consolidación. Bandas atelectásicas en el lóbulo medio. Opacidades subpleurales bibasales, posiblemente por fenómenos hipoventilatorios. Nódulo calcificado de 2 mm en el lóbulo inferior izquierdo, benigno. No se identifica derrame pleural ni neumotórax. Grandes vasos mediastínicos de trayecto y calibre normales. No se identifica linfonodos mediastínicos aumentados de tamaño. Corazón de tamaño normal. El esófago impresiona de pared levemente engrosada en forma difusa, aumentado de calibre y con contenido de retención. Hernia hiatal por deslizamiento.
Impresión diagnóstica: Atelectasias lineales en lóbulo medio. Leve engrosamiento y dilatación esofágica, que puede estar en contexto con enfermedad de base. Hernia hiatal deslizamiento.